Descripción de hallazgos:
Árbol traqueobronquial principal permeable. Escasas fenómenos de impactación mucosa a distal. Leve dilatación bronquial cilíndrica bilateral, sin cambios. No se observan imágenes de condensación. Mayor tamaño de los nódulos sólidos bilaterales de distribución aleatoria conocidos. A modo ejemplo, el nódulo ubicado en el segmento basal lateral del lóbulo inferior derecho, actualmente mide 11 mm y antes medía 6 mm. Trazas de enfisema centrilobulillar. No se identifica derrame pleural ni neumotórax. Corazón de tamaño normal. Grandes vasos mediastínicos de calibre trayecto normales. No se observan linfonodos mediastínicos ni hiliares aumentadas tamaño. Reservorio de quimioterapia ubicado en la región pectoral derecha, con el extremo distal del catéter en la aurícula derecha. Hemangioma en cuerpo vertebral T10, sin cambios.

Impresión:
Metástasis pulmonares bilaterales, de mayor tamaño en el estudio previo. Resto del examen sin cambios significativos.